HALLAZGOS:
El examen confirma presencia de adenopatías en mediastino, paratraqueales superiores, supra aórticas, paratraqueales inferiores y prevasculares. Masa de forma irregular, de 40 mm, ubicada por delante del tronco venosos braquiocefálico izquierdo, con una región central bien delimitada de densidad adiposa, la cual presenta contacto con la pared anterior de la vena cava, y el tronco venoso braquiocefálico izquierdo, sin invasión de la pared ni del lumen. Tampoco se observa invasión de otras estructuras vasculares cervicales inferiores o del mediastino. Adenopatías cervicales inferiores en compartimento yugular inferior izquierdo, de centro necrótico. Adenopatía paraaórtica derecha en región retrocrural cercana al hiato diafragmático, de 2 cm. La aorta torácica de calibre normal, los troncos supraaórticos con secuencia de origen convencional permeables. Vía aérea central permeable, parénquima pulmonar adecuadamente insuflado, sin imágenes de condensación ni nódulos. No observo derrame pleural. En relación al décimo arco costal posterior derecho se observa una lesión ovalada bien delimitada, con densidad de -15 UH, que mide 16 mm, posiblemente de origen neural.

IMPRESIÓN:
Masa del mediastino anterior con características sugerentes de teratoma. Poliadenopatías mediastínicas. Leve compresión de la vena cava superior y tronco venoso izquierdo, sin evidencia de invasión de dichas estructuras, ni signos de irresecabilidad. Adenopatías cervicales inferiores y retrocrurales. Lesión de la pared torácica adyacente a arco costal, posiblemente de origen neural.